INFORME DE TC DE TÓRAX

HALLAZGOS:
Examen técnicamente adecuado, con buena opacificación de la arteria pulmonar y sus ramas. No se observan defectos de llene en el árbol arterial pulmonar compatibles con trombos. Tronco de la arteria pulmonar de 30 mm de diámetro. Cámaras cardiacas de tamaño conservado, con relación VD/VI < 1. Grandes vasos mediastínicos sin alteraciones. Ateromatosis aortica. No se observan linfonodos mediastínicos aumentados de tamaño. Superficies pleurales y pericardio sin alteraciones. Árbol traqueo-bronquial principal permeable. Pulmones adecuadamente insuflados, sin imágenes de condensación ni nódulos mayores de 4 mm Esqueleto torácico sin lesiones. Tiorideas aumentada de tamaño con nódulos bilaterales de hasta 15 mm. En cortes abdominales se observa vesicula escleroaterófica, aneurismas sacular esplenico parcialmente calcificado, nodulos suprarrenales bilaterales mayor a izquierda de hasta 20 mm.

IMPRESIÓN DIAGNÓSTICA:
Examen sin evidencias de tromboembolismo pulmonar. Ateromatosis aórtica. Bocio tiroideo multinodular, se sugiere evaluación por ecografía. Vesicula escleroaterófica. Pequeño aneurisma sacular esplenico. Nódulos suprarrenales bilaterales mayor a izquierda.